Tomografía computada de tórax
Hallazgos: Árbol tráqueo-bronquial principal permeable. Grandes vasos mediastínicos de trayecto y calibre normal. Escasas placas ateromatosas calcificadas en las paredes del arco aortico y en la arteria subclavia izquierda. Persisten los pequeños nodulos pulmonares previamente descritos. Se identifica otro nódulo de 2mm en segmento anterior de LSD ya presente en examen previo, sin variaciones. Atelectasia del lobulo medio, con bronquiectasias por tracción. Banda atelectasica en la base del lóbulo inferior izquierdo. Focos aislados de vidrio esmerilado en el segmento posterior del LSD, que no se encontraban en estudio previo, podrían corresponder a cuadro iflamatorio-infeccioso. No se observa derrame pleural. No se observa linfonodos mediastínicos aumentados de tamaño. Corazón de tamaño normal. Calcificaciones en la arteria coronaria descendente anterior. Nodulo hipodenso de 6 mm en el lobulo tiroídeo izquierdo.
Impresión diagnóstica: Persisten pequeños nodulos pulmonares, estables en tamaño. Ateromatosis calcica aortica y coronaria. Nodulo tiroideo izquierdo. Foco inflamatorio en el lobulo superior derecho.